Tomografía computada de tórax
Descripción de hallazgos: Vía aérea principal permeable. La opacidad nodular mixta periférica ubicada en la cara posterior del lóbulo inferior derecho mide 26 x 17 mm (imagen 225), con componente sólido de aproximadamente 11 mm, no muestra variaciones significativas. Persiste cicatriz parenquimatosa pulmonar parcialmente calcificada en segmento ápico posterior del pulmón izquierdo (imagen 69). Bronquiectasias cilíndricas en ambos lóbulos inferiores, de mayor cuantía a izquierda. Persisten las opacidades irregulares apicales, que impresionan cicatriciales y tenue retículo intralobulillar periférico en los lóbulos inferiores, impresiona de leve mayor cuantía. Corazón de tamaño normal, pericardio sin alteraciones. Ateromatosis coronaria. Grandes vasos mediastínicos de trayecto y calibre normales. Calcificaciones aisladas en aorta ascendente, cayado aórtico y origen de la arteria subclavia izquierda. No se observan linfonodos mediastínicos aumentados de tamaño. Esqueleto torácico sin lesiones traumáticas ni infiltrativas evidentes.
Impresión: Nódulo mixto de lóbulo inferior derecho, consistente con una lesión neoplásica pulmonar, sin cambios significativos respecto a estudio previo. Alteración pulmonar intersticial de limitada extensión, si bien muestra progresión respecto a estudios previos. Ateromatosis aórtica, coronaria y de vasos supra aórticos.